Informe de TC de tórax

Hallazgos:
Examen técnicamente adecuado, con buena opacificación de la arteria pulmonar y sus ramas. No se observa defectos de llene en las ramas de la arteria pulmonar compatibles con trombos. Tronco de la arteria pulmonar de 20 mm de diámetro. Leve aumento de tamaño de la aurícula izquierda, con relación VD/VI < 1. Ateromatosis coronaria. No se observa derrame pericárdico. Calcificaciones en músculo papilares izquierdos. Moderado derrame pleural bilateral. Grandes vasos mediastínicos sin alteraciones. Ateromatosis calcificada aórtica y de vasos supra-aórticos. No se observa linfonodos mediastínicos mayores de 10 mm. Tráquea y bronquios principales permeables. Tubo endotraqueal a 52 mm de la carina. Enfisema centrolobulillar aislado. Imágenes quísticas en segmento apical del LSD asociadas a bronquiectasias por tracción y retracciones pleurales, de aspecto cicatricial, sin variación. Nódulos sólidos de 10 mm en segmento anterior del LSI (imagen 64), de 8 mm (imagen 86) en el segmento posterior del LSD y subpleural de 6 mm (imagen 78) en LSD, sin cambios. Nódulos calcificados bilaterales de hasta 4 mm, benignos. Esqueleto torácico sin lesiones de aspecto agresivo. Signo de laminectomía izquierda en tercera a quinta vértebra dorsal. Sonda enteral avanzada bajo el diafragma con giro reverso en estómago y extremo distal en tercio distal del esófago. Catéter yugular derecho con extremo distal en vena cava superior.

Impresión:
Examen sin evidencia de tromboembolismo pulmonar. Moderado derrame pleural bilateral. Enfisema pulmonar leve. Ateromatosis aórtica y coronaria. Atelectasias en lóbulos inferiores. Nódulos pulmonares bilaterales de naturaleza indeterminada. Sonda enteral mal posicionada, con extremo distal en esófago distal.